Hallazgos: Árbol traqueo-bronquial principal permeable. Pulmones sin imágenes de condensación. Nódulos sólidos pulmonares en el lóbulo medio, uno de 7 mm en el segmento lateral (imagen 219) y otro de 4 mm en el segmento medial (imagen 165), sin cambios. No han aparecido otros nódulos pulmonares. Superficies pleurales y pericardio sin alteraciones. Corazón de tamaño normal. Grandes vasos mediastínicos de trayecto y calibre normales. Leve ateromatosis mixta aórtica. No se observan linfonodos mediastínicos aumentados de tamaño. Esqueleto torácico sin lesiones infiltrativas. Leves cambios degenerativos de la columna dorsal.
Impresión: Control de nódulos pulmonares derechos sin variaciones significativas. Leve ateromatosis aórtica.